TC de tórax

Hallazgos:
Árbol tráqueo-bronquial principal permeable. Grandes vasos mediastínicos de trayecto y calibre normal, con algunas calcificaciones parietales en arco aórtico. Pulmones hiperinsuflados, con extenso enfisema centrolobulillar y paraseptal, de predominio en lóbulos superiores, sin cambios. Opacidades en segmento apical del LSD, apico posterior del LSI de aspecto cicatricial. Foco de condensación lingular superior, presenta menor tamaño en comparación a examen previo, en este control mide 18 mm. de diámetro mayor. Múltiples nódulos pulmonares bilaterales menores de 5 mm, sin variación. No se observa derrame en este control. Linfonodos mediastínicos menores de 10 mm. de diámetro menor. Corazón de tamaño normal, con algunas calcificaciones en arterias coronarias. Adenopatías hiliares bilaterales sin cambios.

Impresión:
Disminución de tamaño del foco de condensación lingular, en comparación a examen previo. Extenso enfisema pulmonar.